Tomografía computada de tórax

Hallazgos:
Vía aérea principal permeable. No se observa de condensación. Atelectasias subsegmentarias en los lóbulos inferiores. Pequeño nódulo paracisural derecho de 3 mm. (imagen 171) y nódulo sólido de 5 mm. en segmento lateral del lóbulo medio (imagen 180). No se observa derrame pleural. Grandes vasos mediastínicos de calibre conservado. Reservorio de quimioterapia en pared torácica anterior izquierda con catéter con extremo en vena cava superior. Corazón de tamaño normal. Linfonodos mediastínicos e hiliares de tamaño normal.

Impresión:
Pequeños nódulos pulmonares de naturaleza indeterminada.